Hallazgos: Se obtuvo adecuada representación del territorio arterial pulmonar con la inyección del contraste endovenoso. El tronco de la arteria pulmonar es de calibre normal. No se observa defecto de llene hasta nivel subsegmentario. Árbol traqueo bronquial principal permeable. Atelectasias subsegmentarias en ambos lóbulos inferiores. Aorta torácica de calibre normal, sin alteraciones parietales. Corazón de tamaño normal con relación VD-VI menor a 1.
Impresión: Sin evidencia de trombo embolismo pulmonar actual. Atelectasias en ambos lóbulos inferiores.